Tomografía computada de tórax
Antecedentes clínicos: Obs tromboembolismo pulmonar.
Hallazgos: En el territorio vascular pulmonar no se observan defectos de llene que sugieran trombos. El tronco de la arteria pulmonar aumentada de calibre, mide 32 mm. Corazón levemente aumentado de tamaño. La relación VD - VI es menor de 1. No se observan trombos intracavitarios. Leve derrame pericárdico. Aorta torácica de trayecto y calibre conservado. No se observan adenopatías mediastínicas o hiliares. Tráquea y bronquios permeables. No se observan focos de condensación o nódulos mayores de 3 mm. Leve derrame pleural izquierdo con atelectasia pasiva adyacente. Mínimo derrame pleural derecho y banda atelectásica gruesa basal posterior derecha. Atelectasia subsegmentaria en el lóbulo medio. Estructura ósea sin lesiones destructivas o infiltrativas.
Impresión: Examen sin hallazgos sugerentes tromboembolismo pulmonar. Leve derrame pleural bilateral y atelectasias basales bilaterales. Leve derrame pericárdico.